Hallazgos: Tráquea y bronquios principales permeables. No se demostró nódulos pulmonares sospechosos. Persiste compromiso pulmonar difuso caracterizado por opacidades reticulares finas, de distribución periférica, con respeto relativo subpleural y asociado a bronquiectasias por tracción. En el mediastino no observo adenopatías. No hay derrame pleural ni pericárdico. Aorta y arteria pulmonar de calibre normal. Corazón de tamaño normal.
Impresión: Control de neoplasia gástrica. No observo evidencia de compromiso secundario torácico. Enfermedad pulmonar difusa de patrón no consistente con UIP.